Informe de TC de tórax
Hallazgos: Árbol traqueo-bronquial principal permeable. Disminución de volumen del campo pulmonar izquierdo por lobectomía inferior izquierda y clips quirúrgicos en hilio. Opacidades reticulares de aspecto cicatricial en língula, sin variaciones. Los nódulos sólidos paracisural derecho de 4 mm (Imagen 149) y en el segmento apicosposterior del LSI de 6 mm (imagen 143), no muestran variaciones significativas. Los nódulos en vidrio esmerilado de 6 mm en segmentos ápico-posterior del LSI (imagen 98 ) y basal lateral del LID (imagen 269), y el de 4 mm (Imagen 165) tampoco muestran variaciones. No han aparecido nuevos nódulos sospechosos, ni imágenes de condensación. Superficies pleurales y pericardio sin alteraciones. Corazón de tamaño normal. Aorta y grandes vasos mediastínicos de trayecto y calibre normales. No se observan linfonodos mediastínicos aumentados de tamaño.
Impresión: Control de cáncer pulmonar tratado, con estabilidad de los nódulos pulmonares respecto a examenes previos del 2015 y 2016.